Tomografía computada de tórax

Hallazgos:
Foco de condensación periférico en segmentos basales de LID, con escaso broncograma aéreo y área central de menor densidad. Presenta contorno convexo hacia el hilio. No se observa derrame pleural. No se observa neumotórax. Tráquea y bronquios principales permeables. No se observa linfonodos mediastínicos aumentados de tamaño. Placas calcificadas en las paredes aórticas y vasos supraaórticos. Corazón de tamaño normal. Calcificaciones en territorio de arterias coronarias. Pericardio fino. Tronco de la arteria pulmonar de calibre normal.

Impresión diagnóstica:
Foco de condensación de LID, cuyas características son sugerentes de infarto pulmonar. Ateromatosis aorto- coronaria.